TC DE TÓRAX
HALLAZGOS: Pulmones adecuadamente insuflados. Tráquea y bronquios principales permeables de calibre conservado. Se identifica pequeño saliente de perfil en la pared traqueal póstero lateral derecha de aproximadamente 3 mm a la altura del cayado aórtico, compatible con un divertículo. No se observan imágenes de condensación. Se observan dos imágenes nodulares menores a 3 mm en la periferia del lóbulo inferior y superior derecho, compatibles con linfonodos intrapulmonares. Tenues opacidades en vidrio esmerilado en el lóbulo inferior izquierdo, de aspecto inflamatorio. Grandes vasos mediastínicos de trayecto y calibre conservado. El tronco de la arteria pulmonar mide 19 mm de diámetro, la aorta ascendente 22 mm y la aorta descendente 19 mm de diámetro respectivamente. No se observan linfonodos mediastínicos ni hiliares aumentados de tamaño. Corazón de tamaño normal. Pericardio sin alteraciones. No se observa derrame pleural. Tiroides de morfología y densidad conservada. Esqueleto torácico sin alteraciones.
IMPRESIÓN: Estudio tomográfico contrastado de tórax sin evidencia de diseminación intra torácica de la enfermedad de base. Tenues opacidades en LII, de aspecto inflamatorio.